TC de tórax
Descripción de hallazgos: Árbol traqueo-bronquial principal permeable. Pequeñas imágenes de impactación mucosa de la vía aérea. Nódulo de 3 mm en segmento apical de lóbulo superior derecho (imagen 37). No se observa imágenes de condensación. No se observa derrame pleural ni pericárdico. Corazón de tamaño normal. Grandes vasos mediastínicos de calibre y trayecto normal. Pequeña placa de ateroma calcificada en cayado aórtico. No se observa linfonodos mediastínicos aumentados de tamaño. Esqueleto torácico con lesiones escleróticas en plataformas de algunos cuerpos vertebrales compatibles con patología degenerativa. Reservorio de quimioterapia localizado en región pectoral mayor izquierda, con extremo distal en vena cava superior.
Impresión diagnóstica: Nódulo pulmonar derecho inespecífico. Ateromatosis aórtica incipiente.